HALLAZGOS: Árbol traqueo-bronquial principal permeable, con engrosamiento de las paredes bronquiales difusas y bronquiectasias cilíndricas de ambos lóbulos inferiores. Foco de condensación en el segmento anterior del lóbulo superior derecho y lóbulo medio, otro pequeño foco en el segmento basal lateral del lóbulo inferior derecho. Focos de vidrio esmerilado y algunos nódulos centrolobulillares en língula y segmentos basales del lóbulo inferior izquierdo. Atelectasias lineales basales bilaterales. Superficies pleurales y pericardio sin alteraciones. Corazón de tamaño normal. Grandes vasos mediastínicos de trayecto y calibre normales. Ateromatosis aórtica. Múltiples adenopatías mediastínicas paratraqueales derechas, subaórticas, subcarinales, paracardíaca e hiliares derechas. Esqueleto torácico sin lesiones traumáticas ni infiltrativas evidentes.
IMPRESIÓN: Múltiples focos de condensación y vidrio esmerilado en el lóbulo superior e inferior derecho, lóbulo medio, lóbulo inferior derecho y língula, de probable origen infeccioso. Bronquiectasias en ambos lóbulos inferiores. Múltiples adenopatías mediastínicas.